Hallazgos: Examen técnicamente adecuado, con buena opacificación de la arteria pulmonar y sus ramas. No se observa defectos de llenado en el árbol arterial pulmonar compatibles con trombos. Tronco de la arteria pulmonar de 32 mm de diámetro, con disminución de calibre de la rama principal derecha en relación a masa pulmonar conocida, que además comprime la vena cava superior, la vena innominada y la vena pulmonar superior derecha. El resto de los grandes vasos mediastínicos son de trayecto y calibre conservados. Cámaras cardiacas de tamaño conservado, con relación VD/VI < 1. Ha aparecido pequeña cantidad de derrame pleural bilateral, mayor a derecha. Masa pulmonar conocida, sin variaciones significativas respecto de examen previo. Leve acuñamiento del cuerpo vertebral T8. Leve cantidad líquido libre peritoneal perihepático y en gotiera parietocólica izquierda. El resto del examen no muestra nuevos hallazgos que consignar.
Impresión: Examen sin evidencias de tromboembolismo pulmonar. Aparición de leve derrame pleural bilateral.